HALLAZGOS: Tráquea y bronquios permeables y de calibre normal. No se observan focos de condensación. Opacidades de aspecto hipoventilatorio basal bilateral. En el territorio vascular pulmonar no se observan defectos de llene que sugieran tromboembolismo. Aumento de calibre del tronco de la arteria pulmonar con aspecto de una hipertensión pulmonar. Linfonodos mediastínicos, axilares, y nódulos pulmonares sin variación al comparar con el estudio anterior.
IMPRESIÓN: Examen negativo para tromboembolismo pulmonar. No se observan signos de un foco infeccioso pulmonar. Signos de hipertensión pulmonar.